Hallazgos:
Arteria pulmonar y sus ramas lobares y segmentarias permeables, de calibre y trayecto conservados, sin imágenes intraluminales sugerentes de trombos. Arteria pulmonar de calibre conservado. Relacion VD/ VI menor a 1 Aorta de trayecto y calibre normales. Cavidades cardíacas de tamaño normal No observo linfonodos mediastinicos aumentados de tamaño. Bandas atelectásicas posteriores bilaterales

Impresión:
Exámen sin signos actuales de TEP.